Informe de TC de tórax

Hallazgos:
Tráquea y bronquios principales permeables. Pulmones adecuadamente insuflados. No se observa focos de condensación ni nódulos sospechosos. Corazón de tamaño normal. Superficies pleurales y pericardio sin alteraciones. Grandes vasos mediastínicos de calibre y trayecto conservados. Linfonodos cervicales inferiores izquierdos y mediastínicos de hasta 10 mm. No se observa adenopatías hiliares ni axilares. Esqueleto torácico sin lesiones de aspecto agresivo. Pequeñas lesiones hipodensas hepáticas menores de 5mm.

Impresión:
Pequeñas lesiones hepáticas hipodensas, no caracterizables en este estudio.